TC de tórax
Descripción de hallazgos: Árbol tráqueo-bronquial principal permeable. Grandes vasos mediastínicos de trayecto y calibre normal. Pulmones bien insuflados, sin sombras de condensación. Pequeño nódulo del LSD sin variaciones con respecto a estudio previo No se observa linfonodos mediastínicos aumentados de tamaño. Corazón de tamaño normal. No se observa derrame pericárdico.´ Mediastino anterior ocupado por remanente timico, sin variaciones con respecto a control previo.
Impresión diagnóstica: Pequeño nódulo del lobulo superior derecho de aspecto benigno (estable en tamaño por mas de dos años). .